Tomografía computada de tórax

Hallazgos:
Árbol traqueobronquial principal permeable. Parénquima pulmonar sin imágenes de condensación ni nódulos sospechosos. Superficies pleurales y pericardio sin alteraciones. Corazón de tamaño normal. Grandes vasos mediastínicos de trayecto y calibre normales. La arteria pulmonar mide 27 mm y aorta ascendente 32 mm. El trayecto del ducto arterioso se observa permeable al menos en su porción aórtica. El extremo pulmonar se visualiza parcialmente. En el territorio vascular pulmonar no se observan defectos de llene que sugieran trombos. No se observam linfonodos mediastínicos aumentados de tamaño. No se aprecia lesiones óseas traumáticas ni destructivas.